TC de tórax
Hallazgos: Examen técnicamente adecuado, con buena opacificación de la arteria pulmonar y sus ramas. No se observan defectos de llene en el árbol arterial pulmonar compatibles con trombos. Tronco de la arteria pulmonar de 23 mm de diámetro. Cámaras cardiacas de tamaño conservado, con relación VD/VI < 1. Calcificaciones coronarias. Leve derrame pericárdico, de discreta mayor cuantía que en examen previo. Aorta torácica de trayecto y calibre normales, con numerosas placas de ateroma parcialmente calcificadas. Troncos supraaórticos permeables y de calibre conservado. Adenopatías hiliares derechas, cervicales inferiores derechas, mediastínicas a nivel paratraqueal derecho superiores e inferiores, subcarinales y periesofágicas bilaterales de hasta 21 mm, sin cambios. A nivel hiliar derecho se disponen en conglomerado estenosando las estructuras broncovasculares, sin ocluirlas. Ha aumentado el derrame pleural derecho, sin signos de loculación. Árbol tráqueo-bronquial principal permeable. Secreciones en ambos bronquios principales. Moderado enfisema paraseptal y centrolobulillar de predominio en lóbulos superiores. Ha aumentado en extensión el foco de condensación masiforme en el lóbulo inferior derecho, principalmente en los segmentos superior, basal posterior y lateral, heterogéneo, con áreas hipodensas de menor atenuación hacia su aspecto superior. Actualmente mide hasta 80 mm en el plano axial. Engrosamiento del intersticio axial y formación de septos en el pulmón derecho, especialmente en el lóbulo inferior. Glándula tiroides aumentada de tamaño, multinodular, sin cambios. Esqueleto torácico sin lesiones traumáticas ni infiltrativas evidentes.
Impresión: Examen sin evidencias para tromboembolismo pulmonar. Aumento de extensión de la masa pulmonar en lóbulo inferior derecho. Puede ser por compromiso inflamatorio-infeccioso sobreagregado. Derrame pleural derecho, de mayor cuantía que en examen previo. Leve derrame pericárdico, de mayor cuantía que en examen previo. Resto del examen sin cambios significativos.